Informe de TC de tórax

Descripción de hallazgos:
Artefacto de movimiento e hipoinsuflación que limitan la evaluación. En este estudio no dirigido se identifican defectos de llene hipodensos de las ramas de la arteria pulmonar para el lóbulo superior izquierdo, lóbulo medio y para el lóbulo inferior izquierdo y sus ramas segmentarias. Árbol traqueobronquial principal permeable. Masa pulmonar centrada en el hilio para el lóbulo inferior derecho, que mide 62 x 33 x 61 mm en su diámetros axiales principales y cefalocaudal respectivamente, de bordes espiculados, con cavitaciones y de realce heterogéneo, que compromete principalmente el segmento basal medial y parte del segmento superior del LID. Oblitera bronquios segmentarios del lóbulo inferior e incluso amputa estructuras bronquiales y las ramas arteriales y la vena pulmonar para el lóbulo inferior derecho. Múltiples nódulos pulmonares sólidos bilaterales de distribución aleatoria, la mayoría cavitados, con algunos de mayor tamaño adyacentes a la masa pulmonar, alcanzando hasta 17 mm de diámetro. Leve engrosamiento de septos adyacentes a la masa. Enfisema centrolobulillar bilateral, de predominio en zonas superiores. Bronquiectasias, bronquioloectasias y retículo en regiones anteriores de ambos lóbulos superiores y en el segmento superior del LII, en este último asociado vidrio esmerilado y algunas imágenes de relleno del espacio aéreo. No se observa derrame pleural ni pericárdico. Grandes vasos mediastínicos de trayecto normal. Ateromatosis mixta de la aorta y arteria subclavia izquierda. Numerosos linfonodos mediastínicos que no alcanzan los 10 mm de diámetro. Pequeños linfonodos paracardíacos bilaterales de hasta 6 mm. Corazón de tamaño normal. Adecuada relación de las cámaras ventriculares. Calcificaciones en vasos coronarios. Pequeñas lesiones escleróticas en manubrio esternal, con pérdida de la continuidad de su cortical.

Impresión:
Tromboembolismo pulmonar bilateral de ramas lobares, sin signos de sobrecarga ventricular derecha. Masa de aspecto neoplásico que compromete las estructuras broncovasculares del lóbulo inferior derecho, que posiblemente corresponda a un primario pulmonar. Múltiples nódulos pulmonares sólidos y cavitados bilaterales, compatibles con metástasis. Engrosamiento septal, que puede estar determinado por linfangitis carcinomatosa o congestión linfática. Lesiones óseas del manubrio esternal, de naturaleza indeterminada. Considerar diseminación secundaria. Enfisema centrolobulillar y áreas de fibrosis bilateral. Ateromatosis aórtica y coronaria.